TC de tórax

Hallazgos:
Tráquea y bronquios principales permeables. No se observan imágenes de condensación. Opacidad nodular de 7 mm en segmento ápico posterior del lóbulo superior izquierdo (imagen 39), sin cambios de tamaño con respecto a estudio previo. No se observan otros nódulos mayores de 4 mm.. Superficie pleural y pericardio sin alteraciones. Grandes vasos mediastínicos de calibre y trayecto conservados. Corazón de tamaño normal. No se identifican adenopatías mediastínicas ni axilares. Esqueleto torácico sin lesiones de aspecto destructivo ni infiltrativo evidentes.

Impresión diagnóstica:
Nódulo pulmonar en lóbulo superior izquierdo estable al comparar con estudio previo disponible, de naturaleza indeterminada.